TOMOGRAFÍA COMPUTADA DE TÓRAX
DESCRIPCIÓN DE HALLAZGOS: Árbol tráqueo-bronquial principal permeable. Grandes vasos mediastínicos sin alteraciones, salvo una variante anatómica constituida por la emergencia anómala de la arteria subclavia derecha que nace desde la aorta descendente proximal y cruza hacia la derecha por detrás del esófago (arteria subclavia derecha aberrante). Pulmones bien insuflados. Nódulo periferico de 3 mm en el segmento posterior del lobulo superior derecho. No se observa derrame pleural. No se observa linfonodos mediastínicos aumentados de tamaño. Corazón de tamaño normal.
IMPRESIÓN DIAGNÓSTICA: Nódulo de naturaleza indeterminada en el lobulo superior derecho. Arteria subclavia derecha aberrante.